TC DE TÓRAX

HALLAZGOS:
Árbol tráqueo bronquial principal permeable. No se observa foco de condensación. Atelectásias subsegmentarias en los segmentos basales posteriores, en el lóbulo medio y en la língula. Se observan al menos seis nódulos sólidos bilaterales, de contornos bien delimitados, algunos de ellos lobulados, el mayor a derecha en el lóbulo superior derecho, de 12 mm (Imagen 103). Leve reticulado subpleural bilateral inespecífico. Superficies pleurales y pericardio sin alteraciones. Corazón de tamaño normal. Grandes vasos mediastínicos de calibre y trayecto habituales. Ateromatosis cálcica aórtica y de vasos supra aórticos. No se identifican linfonodos mediastínicos aumentados de tamaño. Esqueleto torácico sin lesiones infiltrativas.

IMPRESIÓN:
Nódulos pulmonares bilaterales compatibles con implantes secundarios. Reticulado subpleural inespecífico. Ateromatosis aórtica y de vasos supra-aórticos.